Descripción de hallazgos: Árbol traqueo-bronquial principal permeable. Pulmones adecuadamente insuflados, no se observa imágenes de condensación. Opacidad en vidrio esmerilado en segmento apicoposterior del LSI de 8 mm(imagen 50), nódulo solido parcialmente calcificado de 7 mm en LII (imagen 220), nódulo calcificado de 2 mm en segmento anterior del LSD (imagen 120), y nódulo en vidrio esmerilado de 5 mm en segmento lingular (imagen 119), sin cambios significativos respecto a examen anterior. No se observa nuevos nódulos. Superficies pleurales y pericardio sin alteraciones. Corazón de tamaño normal. Grandes vasos mediastínicos de trayecto y calibre normales. Ateromatosis aortica y coronaria. No se observan linfonodos mediastínicos aumentados de tamaño. Acuñamiento anterior de plataforma superior de cuerpo vertebral L1, que no se encontraba previamente, y que podría estar en contexto de fractura por aplastamiento. Espondilosis dorsal. En forma incidental se observa un contorno nodular del lóbulo derecho de la glándula tiroides.
Impresión: Opacidad en vidrio esmerilado similar a estudio previo. Nódulos pulmonares bilaterales, sin cambios significativos. Acuñamiento anterior de L1. Ateromatosis aortocoronaria. Posible nódulo tiroideo.